Tomografía computada de tórax
Hallazgos: No se observan defectos de llene en las arterias segmentarias, sugerentes de trombos. Tronco de la pulmonar, mide 23 mm. Corazón de tamaño normal. Relación VD/VI menor a 1. Aorta torácica de trayecto y calibre conservado. La aorta ascendente, mide 31 mm y descendente 24 mm. Arterias bronquiales de calibre conservado. Calcificaciones en arterias coronarias. Marcapaso subcutáneo sobre pectoral izquierdo, con electrodos distales en ventrículo derecho y aurícula derecha. No se observan adenopatías mediastínicas. Árbol traqueo bronquial principal permeable. No se observan imágenes de relleno alveolar, condensación ni nódulos. No se observa derrame pleural. Fracturas costales bilaterales en arcos costales anteriores, con signos de consolidación. No se observan otras lesiones óseas traumáticas ni destructivas.
Impresión diagnóstica: Ateromatosis coronaria. Fracturas costales consolidadas.